Tomografía computada de tórax

Descripción de hallazgos:
Vía aérea principal permeable. No se observa imágenes de condensación Nódulo sólido subpleural de 7 mm (imagen 72) en el segmento apicoposterior del LSI, de contorno parcialmente delimitado, con densidad adiposa. Nódulo calcificado de 6 mm (imagen 176) en el segmento basal anterior del LID, de aspecto benigno. Bandas atelectásicas en los segmentos superior del LID y basal posterior del LII. No se observa derrame pleural ni pericárdico. Corazón de tamaño normal. Grandes vasos mediastínicos de calibre normal, permeables. El tronco de la arteria pulmonar mide 22 mm. No se observan linfonodos mediastínicos mayores de 10 mm, con algunos linfonodos interlobares y lobares derechos calcificados, de aspecto secuelar. No se identifican lesiones óseas traumáticas ni destructivas. Nódulos con densidad de partes blandas en el tejido subcutáneo de ambas regiones pectorales de hasta 24 mm, compatibles con tejido mamario.

Impresión diagnóstica:
Opacidad nodular superior izquierda de aspecto residual.